Descripción de hallazgos:
Árbol traqueo-bronquial principal permeable. No se observa focos de condensación ni nódulos sospechosos. Engrosamiento del intersticio axial y septal interlobulillar liso, mayor en lóbulos inferiores. Pequeña banda atelectásica en el lóbulo medio. Leve derrame pleural derecho. No se observa derrame pleural izquierdo Corazón aumentado de tamaño a expensas de la aurícula izquierda. Superficie pericárdica sin alteraciones. Placas calcificadas en velos de la válvula aórtica y en arterias coronarias. Aorta ascendente levemente dilatada, mide hasta 43 mm. Placas de ateroma calcificadas aórticas. Resto de los grandes vasos mediastínicos de calibre conservados. Linfonodo paratraqueal inferior izquierdo aumentado de tamaño, mide 12 mm. Cambios degenerativos dorsales. Colecistolitiasis.

Impresión:
Signos de edema pulmonar. Leve derrame pleural derecho. Leve dilatación de la aorta ascendente. Ateromatosis aórtica y coronaria y signos de valvulopatía aórtica. Colelitiasis.